Tomografía computada de tórax

Hallazgos:
Adecuado contraste de la arteria pulmonar y sus ramas, no se observaron defectos de llenado que sugieran trombos. Tronco arterial pulmonar de calibre normal. Corazón de tamaño normal, no se observa derrame pericárdico. Aorta torácica permeable de calibre normal, con algunas placas de ateroma calcificadas parietales, así como en el origen de los troncos supraaórticos. No se observaron adenopatías. Vía aérea principal permeable. Leve enfisema pulmonar paraseptal. No se observa focos de condensación. El nódulo de mayor tamaño del segmento basal posterior del lóbulo inferior derecho ha aumentado de 12 a 14 mm. Los restantes nódulos pulmonares permanecen estables. Bandas atelectásicas bibasales. Sin lesiones óseas de carácter agresivo.

Impresión:
Sin evidencia de tromboembolismo pulmonar. Nódulos pulmonares bilaterales, con aumento de tamaño de un nódulo del lóbulo inferior derecho. Ateromatosis aórtica.